Hallazgos:
Árbol traqueo-bronquial principal permeable. No se observan imágenes de condensación ni nódulos sospechosos. Discreto retículo subpleural posterior bilateral, probablemente por hipoventilación. No se observa derrame pleural ni pericárdico. Corazón de tamaño normal. Grandes vasos mediastínicos de calibre trayecto normales. Leve ateromatosis cálcica aórtica. No se observan linfonodos mediastínicos ni hiliares aumentadas de tamaño. Luxación anterior de hombro izquierdo, con fractura del proceso coracoides ipsilateral, con un fragmento de 12 mm desplazado hacia el aspecto medial de la cabeza humeral.

Impresión diagnóstica:
Luxación anterior de hombro izquierdo, con fractura del proceso coracoides ipsilateral. Ateromatosis cálcica aórtica.